Tomografía computada de tórax
Hallazgos: Árbol traqueo-bronquial principal permeable, con engrosamiento de sus paredes. No se observa focos de condensación ni nódulos pulmonares de carácter sospechoso. Mínimo enfisema de predominio centrolobulillar y en lóbulos superiores. Pulmones poco insuflados, en este contexto se observan algunas opacidades reticulares subpleurales que no desaparecen completamente con el prono, persistiendo en regiones posteriores de ambos campos pulmonares, siendo algo mayores en base derecha, língula y lóbulo medio. Escasas Bronquiolectasias y tenue vidrio esmerilado en base derecha. No se observa panalización. Superficies pleurales y pericárdica sin alteraciones. Corazón de tamaño normal. Grandes vasos mediastínicos de calibre y trayecto normales. Origen de la arteria vertebral izquierda del arco aórtico, como variante anatómica. No se observan linfonodos mediastínicos ni hiliares aumentados de tamaño. Esqueleto torácico sin lesiones traumáticas ni infiltrativas evidentes. Cambios degenerativos en columna dorsal. Nódulo hipodenso de 8 mm en el lóbulo tiroideo izquierdo. Nódulo mamario derecho de 13 mm, correlacionar con antecedentes.
Impresión: Examen sin evidencia de diseminación pulmonar. Mínimo enfisema pulmonar. Escaso retículo subpleural de predominio basal, inespecífico. Nódulo tiroideo izquierdo.